TC de tórax

Hallazgos:
Aorta torácica aumentada de calibre y trayecto tortuoso en su segmento descendente, llegando a presentar un diámetro de 86 mm (previo de 70 mm). Presenta un área hiperdensa con forma de semiluna que no compromete compromete el arco ni segmento ascendente y se extiende hasta la unión tóraco-abdominal. Además se identifica una úlcera penetrante lateralizada a izquierda 9 cm sobre las arterias renales. No se observa flap de disección. Tronco de la arteria pulmonar de 33 mm de diámetro. Corazón aumentado de tamaño principalmente a expensas de la aurícula derecha. Pericardio sin alteraciones. Múltiples adenopatías paratraqueales inferiores y subcarinales de hasta 13 mm. Derrame pleural leve bilateral. Árbol traqueo-bronquial principal permeable. Condensaciòn atelectàsica parcial del lóbulo inferior izquierdo. Áreas de engrosamiento septal liso y vidrio esmerilado en los segmentos basales posteriores y laterales de ambos lóbulos inferiores y en el segmento apicoposterior del LSI. Nódulo pulmonar en el segmento superior del lóbulo inferior derecho de 5 mm (imagen 137) Esqueleto torácico sin lesiones de aspecto destructivas ni infiltrativas. Cambios degenerativos intervertebrales dorsales multisegmentarios. Tiroides con múltiples nódulos hipodensos, de mayor tamaño a izquierda. Posible engrosamiento de la pared del esófago superior.

Impresión:
Aneurisma de la aorta torácica en su porción descendente con hematoma intramural tipo B y una úlcera penetrante lateralizada a izquierda a nivel tóraco-abdominal. Aumento de tamaño de la aurícula derecha. Dilatación del tronco de la arteria pulmonar. Derrame pleural leve bilateral, más acentuado a izquierda. Signos de edema pulmonar. Condensaciòn atelectàsica parcial del lóbulo inferior izquierdo Nódulo pulmonar derecho, inespecífico. Posible engrosamiento de la pared del esófago superior. Adenopatías mediastínicas. Nódulos tiroideos.